TC de tórax
Antecedentes clínicos: Neumonía por covid. Paciente grave. Se dispone de Angiotac de tórax del 24 de junio de 2020 para comparar.
Hallazgos: Cánula traqueal aproximadamente a 26 mm de la carina, apoyada sobre la pared izquierda. Nivel líquido aéreo por sobre de la cánula traqueal. Vía aérea distal a la cánula, permeable. Dilatación bronquial en las bases e imágenes quísticas subpleurales, sin variación significativa. Aumento del compromiso pulmonar bilateral, de similar distribución y con mayor consolidación y densidad de los focos de condensación respecto a estudio previo, siendo más evidente en lóbulos superiores y lóbulo inferior derecho. Mayor dilatación del tronco de la arteria pulmonar, que mide 38 mm. Corazón sin cambios. Se agregado leve derrame pericárdico y ha aumentado el leve derrame pleural bilateral. Tubo de drenaje pleural izquierdo con extremo distal en región apicoposterior. Mínimo neumotórax laminar apical y anterior. Pequeña adenopatía paratraqueal superior derecha de 11 mm, reactiva. Catéteres venosos centrales de inserción periférica, el derecho con extremo distal en vena cava superior y el izquierdo insinuado en cava superior. Catéter venoso yugular izquierdo, con extremo distal en aurícula derecha. Sonda enteral avanzada a estómago. Leve disminución de volumen de la imagen sugerente de hematoma en el plano muscular de la pared torácica derecha inferior. Se ha resuelto el enfisema de partes blandas de la pared torácica, persistiendo sólo mínimo neumoperitoneo. Resto sin cambios.
Impresión: Neumonía multifocal con aumento de la consolidación y densidad de los focos conocidos, con persistencia de algunos elementos de organización. Signos de hipertensión pulmonar. Leve derrame pleural bilateral y pericárdico. Imagen sugerente de hematoma de la pared torácica derecha, de menor volumen. Resolución del enfisema de las partes blandas toracoabdominales y mínimo neumoperitoneo.